Informe de TC de tórax

Descripción de hallazgos:
Vía aérea principal permeable. Imágenes nodulares sólidas, destacando la de mayor tamaño que mide 14 mm, de bordes algo espiculados y localizada en segmento superior del LID (imagen 102). También se observan otras lesiones nodulares sólidas más pequeñas de hasta 7 mm en lóbulo medio, segmento anterior del LSD, língula y segmento superior del LII. No se identifican focos de condensación. No se observa derrame pleural ni pericárdico significativos. Corazón de tamaño normal. Adenopatías retrocurales derechas de hasta 10 mm y otras pequeñas en cadena mamaria interna derecha de 5 mm. Algunos linfonodos prevasculares y epipericárdicos derechos de hasta 6 mm. Linfonodos parcialmente calcificados hiliares derechos. Grandes vasos mediastínicos de trayecto y calibre normales. Ateromatosis aórtica y coronaria. No se identifica lesiones óseas infiltrativas evidentes en esqueleto torácico.. Acuñamiento anterior del cuerpo vertebral de T12. Masa hepática derecha de aspecto neoplásico, ya conocida.

Impresión:
Nódulos pulmonares sólidos, con uno de mayor tamaño en el lóbulo inferior derecho de aspecto sospechoso. Se sugiere controlar su evolución para descartar un origen secundario versus inflamatorio infeccioso. Adenopatías retrocurales y en cadena mamaria interna derechas. Ateromatosis aortocoronaria. Masa hepática de aspecto neoplásico.